Informe de TC de tórax
Hallazgos: Árbol tráqueo-bronquial principal permeable. Grandes vasos mediastínicos de trayecto y calibre normal. Numerosos nódulos pulmonares bilaterales de distintos tamaños, distribuidos al azar, los mayores de hasta 13 mm No se observa derrame pleural. No se observa linfonodos mediastínicos aumentados de tamaño. Corazón de tamaño normal.
Impresión: Los hallazgos descritos son compatibles con implantes secundarios.